Informe de TC de tórax

Hallazgos:
Árbol tráqueo-bronquial principal permeable. Grandes vasos mediastínicos de trayecto y calibre normal. Placas ateromatosas, algunas calcificadas en aorta y vasos supraaorticos. Ateromatosis carotidea. Pulmones bien insuflados. Lesión en lóbulo superior derecho, parte del segmento medial del lóbulo medio y superior del lóbulo inferior, asociado a signos de disminución de volumen del lóbulo superior, sin cambios significativos. Nódulo del segmento apicoposterior del lóbulo superior izquierdo, de 23 mm (previamente media 22 mm). Nódulo pleural en segmento apicoposterior del lóbulo inferior izquierdo, de 6mm, sin cambios. Nódulo pleural en segmento superior del LII que mide 11 mm, (previamente 11mm) No se observa derrame pleural. Bula del vértice izquierdo ocupada con líquido. Ya no se observan imágenes en vidrio esmerilado y árbol en brote, presentes en examen previo. Enfisema paraseptal y centro acinar bilateral de predominio a lóbulos superiores. No se observan signos de derrame pleural ni neumotórax. Linfonodos mediastínicos de tamaño conservado. Corazón de tamaño normal. Leve derrame pericardico sin cambios. Catéter de reservorio de quimioterapia con extremo distal en vena cava superior. Pequeño trombo no obstructivo distal pericateter.

Impresión:
Lesión del LSD estable. Atelectasia de lóbulo superior derecho. Lesiones nodulares izquierdas sin cambios significativos. Enfisema paraseptal y centroacinar. Leve derrame pericardico. Aterosclerosis de aorta y vasos supraaorticos.